Hallazgos: Examen técnicamente adecuado. La arteria pulmonar y sus ramas lobares y segmentarias se encuentran permeables, mide hasta 21 mm. en su eje transverso, no se observan imágenes intraluminales sugerentes de trombos. Aorta de trayecto y calibre normales. Relación ventrículo derecho ventrículo izquierdo es menor a 1. Las cámaras cardíacas de características habituales. No se identifican linfonodos mediastínicos mayores a 10 mm. Tráquea y bronquios principales permeables. No se observa condensaciones parenquimatosas ni nódulos. Pequeños engrosamientos pleurales en parche, bilaterales, que pudiesen estar en el contexto de enfermedad pleural relacionada con asbesto.
Impresión: Examen negativo para tromboembolismo pulmonar